TC de tórax

Descripción de hallazgos:
Falta de representación de la vena yugular interna, y el tronco venoso izquierdos, compatible con una trombosis crónica no recanalizada, abundante circulación venosa colateral perivertebral y por la pared torácica izquierda, hacia la vena ácigos. Venas subclavia, yugular interna derechas, tronco venoso derecho y vena cava superior amplias y permeables. Mínimo derrame pericárdico, que ha disminuido con respecto a control previo. Leve engrosamiento difuso del pericardio sin calcificaciones. Aorta torácica de calibre normal. Arteria subclavia derecha aberrante. Dilatación de la aorta ascendente a 45 mm sin cambios. Reservorio subcutáneo en pared torácica superior derecha con extremo distal del catéter a nivel del tronco venoso derecho. Ateromatosis calcificada aórtica y coronaria, que no ha variado. Tráquea y bronquios principales permeables. Bandas de atelectasia en ambas bases pulmonares. No se demostró nódulos pulmonares sospechosos. El pequeño nódulo del lóbulo medio no ha variado. No se observa derrame, ni engrosamiento pleural.

Impresión:
Resolución de derrame pericárdico y derrame pleural, persiste leve engrosamiento difuso del pericardio aspecto inflamatorio. Secuelas de trombosis no recanalizada antigua de vena yugular interna y tronco venoso izquierdos con circulación colateral efectiva al sistema de la ácigos. Dilatación de aorta ascendente. Ateromatosis aortocoronaria.